TOMOGRAFÍA COMPUTADA DE TÓRAX

HALLAZGOS:
Tráquea y bronquios principales de calibre conservado y permeables. Tronco de la arteria pulmonar, arco aórtico y vasos supraaórticos de calibre conservado. Disminución del calibre de la vena subclavia derecha, con adecuado paso del medio de contraste a la vena cava superior, con desarrollo de colaterales. Adenopatías mediastínicas paratraqueales superiores, inferiores, subcarinales e hiliares derechas, de hasta 37 mm de diámetro mayor. Opacidad de relleno alveolar con áreas de broncograma aéreo en el lóbulo medio asociado a engrosamiento septal y del intersticio axial peribroncovascular. Opacidad nodular de bordes irregulares en el segmento lateral del lóbulo medio, de 9 mm de diámetro mayor. No se observa derrame pleural ni neumotórax. Conglomerado adenopático cervical derecho de hasta 41 mm de diámetro mayor.

IMPRESIÓN:
Adenopatías mediastínicas e hiliares derecha. Aumento de grosor del intersticio axial y periferico en el LSD, compatible con linfangitis carcinomatosa. Las opacidades de relleno alveolar focal y la opacidad nodular pueden corresponder también a manifestación de enfermedad metastásica. Adenopatías cervicales derechas.